TOMOGRAFÍA COMPUTADA DE TÓRAX
HALLAZGOS: Pulmones insuflados, tenues opacidades centrolobulillares en lóbulos superiores. Árbol tráqueo bronquial principal permeable. Pequeña atelectasia subsegmentaria lingular inferior. Superficies pleurales y pericardio sin alteraciones. Corazón de tamaño normal. Grandes vasos mediastínicos de calibre y trayecto normales. Pequeña calcificación en la arteria coronaria izquierda. No se observan linfonodos mediastínicos aumentados de tamaño. Cambios degenerativos dorsales inferiores, caracterizados por espondilosis leve.
IMPRESIÓN: Examen sin evidencias de diseminación torácica. Signos de bronquiolitis respiratoria. Cambios degenerativos dorsales bajos.